TC de tórax

Hallazgos:
Vía aérea principal permeable. Tráquea con morfología en “vaina de sable”, con engrosamiento de las paredes bronquiales y bronquiectasias quísticas en segmento lingular inferior y basales lateral y anteromedial del lóbulo inferior izquierdo. Secreciones en tráquea y bronquios principales. Leve enfisema centrolobulillar y paraseptal. Áreas de menor densidad del parénquima en língula y lóbulo inferior izquierdo, con disminución significativa del calibre de los vasos. Nódulo pulmonar calcificado del lóbulo superior derecho (92), benigno. No se observa nódulos de morfología sospechosa. No se observa imágenes de condensación, derrame pleural ni pericárdico. Atelectasia en banda crónica en el segmento medial del lóbulo medio. Dilatación de la raíz aórtica, mide aproximadamente 49 mm en la región sinusal, en este estudio no gatillado. Restantes vasos mediastínicos de calibre normal. Ateromatosis parcialmente calcificada de la aorta, vasos supraaórticos y coronarias. Aneurisma de la aorta abdominal infrarrenal, parcialmente trombosado. Corazón de tamaño normal. No se identifican linfonodos mediastínicos ni hiliares mayores a 10 mm en su eje menor. No se identifica lesiones óseas traumáticas o destructivas en el esqueleto torácico. Leve disminución de altura cuerpos vertebrales lumbares superiores. Nódulos tiroideos hipodensos en lóbulo derecho. Severa hidronefrosis izquierda asociada a la disminución del grosor de parénquima renal. Lesiones renales derechas hipodensas de aspecto quístico. Colelitiasis, la vesícula está parcialmente distendida, sin embargo, en estas condiciones su pared impresiona engrosada en forma difusa. Lesión nodular ovalada con densidad tejido adiposo de aproximadamente 47 mm en el cuadrante superior derecho del abdomen, compromete el plano muscular de la pared abdominal e impronta la superficie del hígado. Otra lesión de similares características también de densidad de tejido adiposo subescapular derecha de 40 mm.

Impresión:
Bronquiectasias y signos de bronquiolitis constrictiva en língula y lóbulo inferior izquierdo. Leve enfisema pulmonar. Aneurisma de raíz aórtica y aorta abdominal infrarrenal. Ateromatosis aortocoronaria. Nódulos tiroideos derechos. Severa hidronefrosis izquierda. Colelitiasis y engrosamiento parietal vesicular. Lesiones de estirpe lipomatoso subescapular derecha e intraabdominal perihepática.